TOMOGRAFÍA COMPUTADA DE TÓRAX
HALLAZGOS: Examen con importante artefacto de movimiento y adquisición en espiración. Ascenso del hemidiafragma derecho. Árbol traqueo-bronquial principal permeable, con engrosamiento difuso de las paredes bronquiales. Pulmones sin imágenes de condensación. Opacidades nodulares mal definidas en los segmentos anterior del lóbulo superior derecho, superior del lóbulo inferior izquierdo y apicoposterior del lóbulo superior izquierdo. Imágenes reticulares periféricas y engrosamiento septal liso con gradiente ápico - basal, asociado a algunas bronquiolectasias por tracción en los segmentos basales posteriores de los lóbulos inferiores. No se observa panalización. No se identifica derrame pleural. Superficie pericárdica sin alteraciones. Corazón levemente aumentado de tamaño a expensas de la aurícula izquierda. Grandes vasos mediastínicos de calibre normal. Aorta y troncos supraaórticos elongados. Ateromatosis calcificada aortocoronaria. Calcificaciones del anillo mitral y del plano valvular aórtico. Linfonodos paratraqueales inferiores e hiliares derechos hasta 11 mm en el eje menor, parcialmente calcificados. Esqueleto torácico sin lesiones infiltrativas. Disminución difusa de la densidad hepática. Colecistolitiasis.
IMPRESIÓN: Opacidades nodulares pulmonares aisladas bilaterales, que pueden tener un origen inflamatorio. Signos de enfermedad pulmonar intersticial fibrótica, con patrón de posible UIP. Cardiomegalia leve. Ateromatosis aortocoronaria. Esteatosis hepática. Colecistolitiasis.